Tomografía computada de tórax

Hallazgos:
Árbol tráqueo-bronquial principal permeable. Pulmones disminuidos en volumen, con atelectasias en ambos lóbulos inferiores y banda atelectásica en lóbulo medio, sin imágenes de nódulos. Ya no es visible edema insterticial. Derrame pleural mayor a izquierda, que ha disminuido con respecto a examen previo. Grandes vasos mediastínicos de trayecto y calibre normal. Tronco de arteria pulmonar mide 27 mm. Ateromatosis cálcica de aorta torácica y vasos supra aórticos. Corazón aumentado de tamaño. Engrosamiento de velos mitrales y calcificación de velos aorticos. Se observan adenopatías precarinales de hasta 15 mm.

Impresión diagnóstica:
Sin evidencia de diseminación microscópica torácica. Derrame pleural bilateral. Atelectasia de lobulos inferiores y LM. Ateromatosis cálcica de la aorta y vasos supraaórticos. Valvulopatia mitral. Cardiomegalia.